TC de tórax

Hallazgos:
Vía aérea principal permeable Múltiples focos de vidrio esmerilado y condensación en todos los lóbulos pulmonares, de distribución periférica y peribroncovascular de predominio en lóbulos inferiores, asociado a leve engrosamiento septal liso. Nódulo de 4 y 2 mm en el segmento lateral del lóbulo medio (imágenes 170 y 181 respectivamente), indeterminados. Derrame pleural bilateral mayor a derecha, ambos de leve cuantía y sin signos de loculación. No identifico neumotórax. Corazón impresiona aumentado de tamaño de forma global. Leve engrosamiento y derrame pericárdico. Grandes vasos mediastínicos de trayecto normal. Tronco de la arteria pulmonar de 29 mm. Escasas calcificaciones en aorta descendente. Múltiples adenopatías paratraqueales bilaterales de hasta 13 mm a derecha, paraaórticas y supraclaviculares derechas. Hígado de forma y tamaño normal, con disminución difusa de su densidad.

Impresión:
Neumonía multifocal, con patrón sugerente de COVID-19. Signos de edema pulmonar. Derrame pleural bilateral leve. Cardiomegalia asociada a leve derrame pericárdico. Adenopatías mediastínicas y supraclaviculares derechas. Esteatosis hepática. Esplenomegalia leve.